Tomografía computada de tórax
Hallazgos: Árbol tráqueo-bronquial principal permeable. Grandes vasos mediastínicos de trayecto y calibre normal. Pulmones bien insuflados, con focos de condensación en ambos lóbulos inferiores. Atelectasia subsegmentaria en el segmento singular. Leve a moderado derrame pleural bilateral. No se observa linfonodos mediastínicos aumentados de tamaño. Corazón de tamaño normal.
Impresión: Leve a moderado derrame pleural bilateral. Focos de condensación en ambos lóbulos inferiores, que impresionan en el contexto de atelectasia pasiva.